Tomografía computada de tórax
Hallazgos: Vía aérea principal permeable, con algunas secreciones a nivel de la carina. No se observa focos de condensación ni nódulos pulmonares de carácter sospechoso. Quiste aéreo de paredes finas de aproximadamente 17 mm en el segmento basal anterior del lóbulo inferior derecho, inespecífico. Discreto engrosamiento septal liso pulmonar bilateral, significativamente menor que en examen previo. Leve derrame pleural bilateral, de menor cuantía. Aumento de calibre del tronco de la arteria pulmonar, mide 34 mm. Aorta torácica de calibre conservado. Escasas placas de ateroma calcificadas parietales. Corazón de tamaño aumentado. Calcificaciones en el trayecto de las arterias coronarias. Leve derrame pericárdico. No se observa adenopatías. Esqueleto torácico sin lesiones infiltrativas o traumáticas.
Impresión diagnóstica: Leve derrame pleural bilateral. Disminución de los signos de edema pulmonar. Ateromatosis aortocoronaria. Dilatación del tronco de la arteria pulmonar. Cardiomegalia y leve derrame pericárdico.